HALLAZGOS:
Vía aérea principal permeable. No se observa focos de condensación. Tenues opacidades peribroncovasculares en vidrio esmerilado en el segmento basal anteromedial del lóbulo inferior izquierdo asociadas a leve engrosamiento de las paredes bronquiales. No se observa nódulos de morfología sospechosa ni derrame pleural. Trazas de enfisema centrolobulillar. Grandes vasos mediastínicos permeables y de calibre conservado. Corazón de tamaño normal. No se observa derrame pericárdico. No se identificaron adenopatías. Sin lesiones óseas de carácter agresivo.

IMPRESIÓN:
Focos de vidrio esmerilado en el lóbulo inferior izquierdo, posiblemente de origen inflamatorio.